Tomografía computada de tórax

Hallazgos:
Adecuado contraste de la arteria pulmonar y sus ramas principales, sin identificarse defectos de llene sugerentes de trombos. Persiste dilatación de la rama arterial pulmonar izquierda, el tronco pulmonares de calibre conservado. Cámaras cardíacas aumentadas de tamaño, a expensas de las cámaras derechas, con relación VD/VI mayor a 1 y reflujo del medio contraste hacia la vena cava inferior y venas suprahepáticas. No se observa derrame pericárdico. Aorta torácica de calibre normal, con algunas placas de ateroma parietales. No se observa adenopatías mediastínicas. Persiste leve derrame pleural derecho, de menor cuantía que en examen previo. Vía aérea principal permeable, con algunas secreciones en el lumen de la tráquea. No se observa focos de condensación. Algunas imágenes aisladas enfisema centrolobulillar. Leve engrosamiento septal y del intersticio axial en el pulmón derecho, presente estudios previos, sugerente de leve edema. Pequeños nódulos subpleurales pulmonares izquierdos sin variaciones. Ha desaparecido la opacidad triangular periférica del lóbulo superior derecho. Tenues densidades micronodulares mal definidas centrolobulillares y menor densidad del parénquima pulmonar izquierdo, con disminución del número de sus estructuras vasculares, que impresionan en contexto de hipertensión pulmonar. Tiroides heterogénea, algo aumentada de tamaño. Alambres de esternotomía continuos. Persiste acuñamiento de L1 y secuela traumática del arco costal anterior derecho sin cambios. Signos tomográficos de daño hepático crónico.

Impresión:
Sin evidencias de tromboembolismo pulmonar. Leve disminución del derrame pleural derecho. Desaparición de la opacidad pulmonar focal de lóbulo superior derecho. Resto sin cambios significativos.